TC de tórax

Hallazgos:
Árbol tráqueo-bronquial principal permeable. Grandes vasos mediastínicos de trayecto y calibre normal. Pulmones bien insuflados, sin sombras de condensación. Pequeños nodulos pulmonares menores de 4 mm de diámetro, sin variaciones. No se observa derrame pleural. No se observa linfonodos mediastínicos aumentados de tamaño. Corazón de tamaño normal.

Impresión:
Pequeños nodulos pulmonares de naturaleza indeterminada, estables en tamaño. No se observa signos de enfermedad pulmonar intersticial.